DESCRIPCIÓN DE HALLAZGOS:
Árbol tráqueo-bronquial principal permeable. Pulmones poco insuflados. Áreas de relleno alveolar periféricas y atelectasia parcial de lóbulos inferiores. No se observa derrame pleural ni neumotórax. Grandes vasos mediastínicos de trayecto y calibre normales. Linfonodos paratraqueales superiores e inferiores derechos y prevasculares de hasta 10 mm. Y linfonodo paracardiaco derecho de 4 mm. sin cambios al comparar con estudio previo. Corazón de tamaño normal. Implantes mamarios bilaterales.

IMPRESIÓN DIAGNÓSTICA:
Atelectasia parcial de lóbulos inferiores. Linfonodos mediastínicos levemente aumentados de tamaño, sin cambios.